Tomografía computada de tórax

Hallazgos:
Árbol traqueo bronquial principal permeable. Parénquima pulmonar con evidencias de "panal de abeja" de predominio basal y periférico subpleural, presencia de bronquiectasias por tracción, con predominio de las regiones inferiores pulmonares. No se observan focos de condensación Tronco de la arteria pulmonar aumentado de calibre, dilatado hasta 3.7 cm. En la arteria pulmonar derecha, a nivel de la rama descendente se observa una imagen lineal, que impresiona corresponder a secuela de trombo antiguo sin variaciones respecto a ultimo control. En el tronco de la arteria pulmonar izquierda ha aparecido un defecto de llenamiento que ocluye un 50% de su lumen compatible con un tromboembolismo pulmonar agudo (no visible en examen previo) No se observa derrame pleural ni pericárdico. No se observan adenopatías mediastínicas Se observan algunas placas de ateroma calcificadas a nivel del cayado aórtico.

Impresión diagnóstica:
Tromboembolismo pulmonar agudo a nivel de la arteria pulmonar izquierda en su tronco (no visible en examen previo) . Secuela de tromboembolismo pulmonar antiguo, sin variaciones respecto a ultimos controles. Aumento de calibre del tronco de la arteria pulmonar compatible con hipertensión pulmonar. Enfermedad pulmonar difusa con características de UIP.